Descripción de hallazgos: Árbol traqueo-bronquial principal permeable. TOT con su extremo distal a 10 mm de la carina. Pulmones adecuadamente insuflados, con condensaciones atelectásicas bibasales. Leve derrame pleural bilateral. Pericardio sin alteraciones. Corazón de tamaño normal. Grandes vasos mediastínicos de trayecto y calibre normales. Vía venosa yugular izquierda con su extremo distal en vena cava superior. No se observan linfonodos mediastínicos aumentados de tamaño. Esqueleto torácico sin lesiones.
Impresión: Condensaciones atelectásicas bibasales. Leve derrame pleural bilateral.